Hallazgos: Árbol tráqueo-bronquial principal permeable. Grandes vasos mediastínicos de trayecto y calibre normal. Pulmones bien insuflados, sin sombras de condensación. Nódulo de 4,5 mm de diámetro en segmento apicoposterior del lóbulo superior izquierdo, sin cambios respecto a TAC de 19/02/2010. No se observa derrame pleural. No se observa linfonodos mediastínicos aumentados de tamaño. Corazón de tamaño normal.
Impresión diagnóstica: Nódulo pulmonar en segmento apicoposterior del lobulo superior izquierda, sin cambios.